TC DE TÓRAX

HALLAZGOS:
Tráquea y bronquios principales permeables. Engrosamiento difuso de paredes bronquiales, con aspecto de cambios inflamatorios. En el parénquima pulmonar se observan múltiples opacidades nodulares, algunas de ellas centrolobulillares y otros peribronquiales en vidrio esmerilado, principalmente en las regiones superiores de ambos pulmones. Leve imágenes de enfisema pulmonar. No se visualizan focos de condensación. Superficies pleurales normales. En el mediastino los grandes vasos tienen configuración y calibre normal. Ateromatosis aórtica y de arterias coronarias. Corazón de tamaño normal. Engrosamiento pericárdico anterior. No se observan linfonodos hiliares o mediastínicos aumentados de tamaño.

IMPRESIÓN DIAGNÓSTICA:
Enfisema pulmonar. Hallazgos compatibles con enfermedad pulmonar intersticial tipo bronquiolitis respiratoria. Ateromatosis aórtica y de arterias coronarias.